TC de tórax

Hallazgos:
Árbol traqueo-bronquial principal permeable, con leve engrosamiento difuso de la pared bronquial y algunas impactaciones mucosas en la vía aérea periférica. Bronquiolectasias cilíndricas y quísticas en el lóbulo inferior derecho. Extenso enfisema centrolobulillar y paraseptal sustancial difuso de predominio en lóbulos superiores, con algunas bulas en el lóbulo superior derecho, la mayor de ellas mide 64 mm. Focos de relleno alveolar periféricos en los segmentos basales posterior y lateral del lóbulo inferior derecho. Tenue opacidad en vidrio esmerilado peribroncovascular en el segmento apical del lóbulo superior derecho. Nódulos sólidos en el segmento anterior del LSD de 4 mm (imagen 128), de 5 mm en el segmento basal lateral del lóbulo inferior derecho (imagen 262), de 6 mm en el segmento basal posterior del LII (imagen 239). Pequeños nódulos calcificados bilaterales, benignos. Densidades nodulares centrolobulillares en la língula. Superficies pleurales y pericardio sin alteraciones. Corazón de tamaño normal. Ateromatosis cálcica coronaria extensa. Grandes vasos mediastínicos de trayecto y calibre normales. Ateromatosis cálcica aórtica y de vasos supraaórticos. Linfonodos mediastínicos de tamaño menor a 10 mm. Focos escleróticos en el aspecto posterior de la séptima costilla izquierda y en el proceso espinoso de vértebra T4, con aspecto de focos de enostosis.

Impresión diagnóstica:
Extenso enfisema pulmonar. Foco de condensación en el lóbulo inferior derecho, que puede ser de origen inflamatorio o neoplásico, indispensable controlar. Signos inflamatorios de la vía aérea pequeña en la língula y pequeño foco de vidrio esmerilado en el lóbulo superior derecho, posiblemente inflamatorio. Pequeños nódulos pulmonares bilaterales, de naturaleza indeterminada. Bronquiectasias basales derechas. Ateromatosis aortocoronaria y de vasos supraaórticos.